HALLAZGOS: Tráquea y bronquios permeables. Engrosamiento de paredes bronquiales centrales, mayor en los lóbulos inferiores, particularmente a derecha. Derrame pleural derecho leve a moderado, homogéneo, sin signos de organización ni engrosamientos nodulares de la pleura. Se asocia a atelectasia pulmonar adyacente. También se observa atelectasia adyacente en la pared lateral y en relación a la cisura menor. En el resto del parénquima no se identifican nódulos, masas ni focos de condensación. No se observa derrame pleural izquierdo. Arteria pulmonar aumentada de calibre significativamente, en el tronco mide 50 mm. La arteria pulmonar derecha mide 37 mm y la izquierda 27 mm. Corazón aumentado de tamaño con electrodos marcapasos en aurícula y VD. Aorta torácica de trayecto y calibre normal. Placas de ateroma parietales aórticas y arterias coronarias. No se identifican adenopatías mediastínicas o hiliares. Linfonodos cervicales inferiores y axilares normales. En la estructura ósea destaca extenso compromiso esclerótico de columna, cinturas escapulares y costal, que sugiere una infiltración neoplásica. No se observan lesiones líticas o masa de partes blandas en la pared torácica. Colelitiasis y quiste renal derecho como hallazgo incidental.
IMPRESIÓN: Cardiomegalia. Aumento de calibre de la arteria pulmonar, con mayor probabilidad secundario a hipertensión pulmonar. Signos de edema intersticial leve. Derrame pleural derecho leve a moderado. Atelectasia periférica parcial pulmonar derecha. Extenso compromiso óseo esclerótico infiltrativo, de aspecto neoplásico.